TC DE TÓRAX

DESCRIPCIÓN DE HALLAZGOS:
Árbol traqueo-bronquial principal permeable. Pulmones sin imágenes de condensación. Nódulo del segmento anterior del LSI de 6 mm, rodeado de halo en vidrio esmerilado (imagen 121), nódulo sólido de 4 mm del segmento lateral del lóbulo medio (imagen 183) sin cambios en relación a estudio previo. No han aparecido nuevos nódulos. Superficies pleurales y pericardio sin alteraciones. Corazón de tamaño normal. Grandes vasos mediastínicos de calibre y trayecto normal. No se observan linfonodos mayores de 10 mm. Esqueleto torácico sin lesiones traumáticas ni destructivas.

IMPRESIÓN:
Nódulos pulmonares bilaterales estables.